TC de tórax
Hallazgos: Vía aérea principal permeable. Secreciones traqueales. No se observa focos de condensación ni nódulos pulmonares. No se observa derrame pleural ni nódulos pleurales. Grandes vasos mediastínicos permeables y de calibre normal. Corazón de tamaño normal. No se observa derrame pericárdico. No se observa adenopatías mediastínicas. Nódulo mamario derecha sólido mal delimitado de 27 mm aproximadamente y otros nódulos satélite más pequeños. Esto se acompaña de engrosamiento del plano cutáneo y adenopatías axilares y retropectorales derechas de hasta 18 mm. No se observa lesiones óseas destructivas. Nódulo bien delimitado, ovalado, con densidad tejido adiposo en el plano adiposo subcutáneo profundo de la región escapular izquierda, de 46 mm, posiblemente lipoma.
Impresión diagnóstica: Nódulo mamario derecho de aspecto neoplásico asociado a adenopatías axilares y retropectorales ipsilaterales.